Tomografía computada de tórax

Hallazgos:
Aorta ascendente, arco aórtico y descendente en su segmento torácico de calibre normal, permeable. La aorta ascendente presenta un calibre de 31mm y la descendente torácica 22mm aproximadamente. Placas de ateroma calcificados en el arco aórtico y aorta descendente sin estenosis significativa. Troncos arteriales supraaórticos de calibre normal, permeables, con pequeña placas de ateroma calcificados en el tronco braquiocefálico derecho y arteria subclavia izquierda. Placas de ateroma calcificados en arterias coronarias. Arteria pulmonar de calibre normal, mide hasta 21mm de diámetro máximo. No se identifican defectos de llene endoluminales compatibles con trombos. La relación ventrículo derecho - ventrículo izquierdo es menor a 1 y no se observa desviación del tabique interventricular hacia la izquierda. Corazón de tamaño normal. No se observa derrame pericardico. Árbol tráqueo-bronquial principal de calibre normal y permeable. Pulmones bien insuflados, sin condensaciones. Nódulo de 2mm en el segmento anterior del lóbulo superior izquierdo. Nódulo de 6mm en el segmento posterior basal del lóbulo inferior izquierdo. No hay derrame pleural ni neumotórax. No se observa linfonodos mediastínicos mayores a 10 mm.

Impresión:
Examen negativo para síndrome aórtico agudo y para tromboembolismo pulmonar. Nódulos pulmonares de naturaleza indeterminada.